Hallazgos: Adecuado contraste de la arteria pulmonar y ramas principales. No se observa defecto de llene sugerentes de trombos. El tronco de la arteria pulmonar mide 28 mm, con dilatación de ramas arteriales principales. Corazón de tamaño conservado, con una relación VD - VI menor a 1. Calcificaciones en arterias coronarias. Aorta torácica de calibre conservado, con algunas placas de ateroma parcialmente calcificadas parietales. Algunos linfonodos mediastínicos e hiliares menores de 10 mm. Vía aérea principal permeable, con engrosamiento de las paredes bronquiales. No se observa focos de condensación. Alteración de la densidad del parénquima pulmonar, con áreas hipodensas con menor número de estructuras vasculares, dando un patrón de atenuación en “mosaico”. No se observa derrame pleural. Pequeña hernia hiatal por deslizamiento. Leve aumento de tamaño de la glándula tiroides, con una imagen nodular hipodensa en el lóbulo derecho de 7 mm. Imagen focal hipodensa renal derecha de 11 mm.
Impresión: Examen sin evidencias de tromboembolismo pulmonar. Signos de hipertensión pulmonar. Patrón de atenuación en mosaico pulmonar bilateral, que puede estar en el contexto de patología de la vía aérea y/o hipertensión pulmonar. Ateromatosis cálcica aórtica y de arterias coronarias. Pequeña hernia hiatal por deslizamiento.